Descripción de hallazgos:
Examen limitado por artefacto de movimiento y respiracion de la paciente Se logra contraste a nivel de arteria pulmonar y ramas segmentarias. No se observan defectos de llene sugerentes de trombos. Arteria pulmonar a nivel de la bifurcación de calibre normal. Cámaras cardiacas de tamaño normal, sin desviación de septo y con relación VD/VI menor a 1. Árbol tráqueo-bronquial principal permeable. Grandes vasos mediastínicos de trayecto y calibre normal. Pulmones regularmente insuflados, con extenso foco de condensacion periferico que compromete segmentos superior y basales anterior y lateral del lóbulo inferior derecho. Atelectasias subsegmentarias basales derechas. No se observa derrame pleural ni neumotorax. No se observa linfonodos mediastínicos aumentados de tamaño.

Impresión diagnóstica:
Examen sin signos categóricos de tromboembolismo pulmonar. Extenso foco neumónico del lóbulo inferior derecho.